Tomografía computada de tórax
ANTECEDENTES CLINICOS: El árbol traqueo bronquial principal se observa permeable. No se observa focos de condensación. Finas bandas atelectásicas en las bases. Derrame pleural laminar a izquierda. No se observa linfonodos mediastínicos aumentados de tamaño. Cardiomegalia a expensas del ventrículo izquierdo. Derrame pleural izquierdo laminar. Aumento de tamaño del lobulo tiroideo izquierdo, con varios nodulos hipodensos en su espesor. En el hígado se observa varios nódulos hipodensos con realce periférico nodular discontinuo, compatibles con hemangiomas. El mayor mide 5 cm de diámetro.
Impresión: Hemangiomas hepaticos. Bocio.